Informe de TC de tórax

Hallazgos:
Tubo traqueal bien posicionado. Tráquea y bronquios principales permeables. Extensos focos de condensación en ambos lóbulos inferiores, y pequeñas opacidades centro lobulillares en el lóbulo medio superior derecho. Banda parenquimatosa retráctil de aspecto cicatricial en el lóbulo superior derecho. En este estudio no contrastado no observo adenopatías mediastínicas. No hay derrame pleural. Esófago torácico de características normales con una sonda enteral dirigida hacia el abdomen. Vía venosa central yugular derecha con extremo distal en vena cava superior. Aorta y arteria pulmonar de calibre normal. Corazón de tamaño conservado. En segmentos visibles del abdomen llama la atención disminución de coeficiente de atenuación del hígado compatible con esteatosis hepática.

Impresión:
Neumonía multilobar. Hígado graso.